Informe de TC de tórax
Descripción de hallazgos: Examen limitado por artefactos de movimiento. Se obtuvo buena representación del tronco y las ramas de la arteria pulmonar. No se observan defectos de llenado sugerentes de trombos. El calibre en el tronco de la arteria pulmonar se encuentra en el límite superior alcanzando hasta 3 cm. Adecuada relación entre el diámetro del ventrículo derecho y el ventrículo izquierdo el cual es menor a uno. Importante derrame pericárdico. Condensaciones de aspecto atelectásico lineales basales bilaterales en ambos segmentos posteriores mayor a izquierda asociado a derrame pleural bilateral también mayor izquierda. El calibre de las arterias bronquiales se encuentra dentro de límites normales.
Impresión: Examen negativo para TEP. Condensaciones atelectásicas bilaterales bibasales, mayor a izquierda. Moderado a severo derrame pericárdico. Derrame pleural bilateral mayor a izquierda.